DESCRIPCIÓN DE HALLAZGOS: Vía aérea principal permeable. No se observa focos de condensación. Nódulos pulmonares bilaterales, la mayoría de ellos subpleurales y de predominio en lóbulos inferiores de hasta 5 mm, en número de aproximadamente 10. No se observa derrame pleural. Grandes vasos mediastínicos permeables y de calibre conservado. Corazón de tamaño normal. Linfonodos mediastínicos de tamaño normal. Nódulo hipodenso tiroideo izquierdo de 7 mm. Esqueleto torácico sin lesiones destructivas.
IMPRESIÓN: Nódulos pulmonares bilaterales de naturaleza indeterminada. Pequeño nódulo tiroideo izquierdo.